Antecedentes: TEP
Hallazgos: Examen técnicamente adecuado con buena opacificación arteria pulmonar y de sus mamas. No se observan defectos de llene en el árbol arterial pulmonar compatibles con trombos. Tronco de la arteria pulmonar de 22 mm de diámetro. Cámaras cardiacas de tamaño conservado, con relación VD/VI menor a 1. Grandes vasos mediastínico de trayecto y calibre conservado. No se observan linfonodos mediastínicos aumentados de tamaño. Leve derrame pericárdico, de hasta 9 mm de espesor. Leve derrame pleural izquierdo, de densidad líquida. Vía aérea principal permeable. Leve ascenso del hemidiafragma derecho. No se observan imágenes de condensación. Atelectasias subsegmentarias en ambos lóbulos inferiores y bandas en lóbulo medio y língula. No se observan nódulos pulmonares mayores 5 mm. Esqueleto torácico sin lesiones óseas traumáticas ni destructivas evidentes.
Impresión diagnóstica: Examen sin evidencia de tromboembolismo pulmonar. Leve derrame pericárdico y pleural izquierdo. Atelectasias bilaterales.